TC de tórax
Hallazgos: Árbol traqueo-bronquial principal permeable. Leve engrosamiento difuso de las paredes bronquiales para el LM, con presencia de bronquiectasia por tracción y dilatación focal del bronquio para el segmento medial.Leve dilatación bronquial cilíndrica en el segmento lingular inferior. Pulmones adecuadamente insuflados, sin imágenes de condensación. No se aprecian nódulos sospechosos. Se observan algunos nódulos pulmonares subpleurales, el mayor de 6 mm en el segmento medial del LM (imagen 227), con el aspecto de linfonodos intrapulmonares. Superficies pleurales y pericardio sin alteraciones. Corazón de tamaño normal. Grandes vasos mediastínicos de trayecto y calibre normales. No se observan linfonodos mediastínicos aumentados de tamaño. Esqueleto torácico sin lesiones destructivas evidentes. Lesiones escleróticas con el aspecto de focos de enostosis en cuerpos de vertebras T1 (1089 UH) y T12 (1324 UH). Reservorio de quimioterapia con extremo distal del catéter en vena cava superior. Pequeños nódulos tiroideos. Elementos metálicos de sutura en unión esófago-gástrica.
Impresión: Examen sin evidencia de diseminación torácica. Bronquiectasias aisladas en el LM y língula.